Hallazgos: Árbol traqueo-bronquial principal permeable. No se observan imágenes de condensación. Nódulo sólido subpleural de 5 mm en el segmento basal lateral del lóbulo inferior izquierdo, sin cambios (imagen 203). No han aparecido nuevos nódulos pulmonares sospechosos. Masa mediastínica anterior y superior que envuelve la aorta ascendente y arco aórtico sin determinar estenosis, de significativo menor tamaño respecto a estudio previo. Actualmente mide 44 x 28 x 50 mm en los diámetros transverso, anteroposterior y cefalocaudal respectivamente (antes 64 x 60 x 67 mm). Persiste oclusión casi completa de la vena braquiocefálica izquierda, la cual en control actual muestra paso filiforme del contraste, con redistribución del flujo hacia la hemiácigos accesoria. También persisten los signos de trombosis parcial de la vena cava superior, con extensión hacia las venas yugular interna y subclavia derechas. Vena ácigos permeable, desembocando en la vena cava superior. Leve disminución de tamaño de adenopatías mediastínicas, la de mayor tamaño paratraqueal inferior derecha, mide 13 mm en control actual. Superficies pleurales y pericardio sin alteraciones. Corazón de tamaño normal. Persisten múltiples pequeñas lesiones hipodensas de hasta 6 mm en esqueleto torácico axial. Lesión con densidad de grasa ( -110 UH) y de morfología fusiforme en musculatura paravertebral derecha de 36 x 11 x 49 mm en sus ejes transverso, anteroposterior y longitudinal respectivamente, que impresiona corresponder a una lesión de estirpe lipomatosa, sin cambios. Expansor mamario con reservorio en región pectoral derecha.
Impresión diagnóstica: Masa del mediastino anterior superior concordante con antecedente de linfoma, de significativo menor tamaño al comparar con estudio previo. Persisten los signos de oclusión de la vena cava superior y troncos venosos braquiocefálicos, así como la trombosis de la vena yugular interna derecha. Adenopatías mediastínicas, de leve menor tamaño. Nódulo pulmonar izquierdo, sin cambios. Lesiones hipodensas del esqueleto axial, sin variaciones significativas.